Informe de TC de tórax
Antecedentes: Cáncer cérvico - uterino operado. Se compara con tomografía de 2014.
Hallazgos: Vía aérea principal permeable. No se observa focos de condensación. El nódulo sólido de 3 mm del segmento apical de lóbulo superior derecho ya no es visible. Han aparecido dos pequeños nódulos de 2 mm en los lóbulos superiores (imágenes 19 y 25). Restantes pequeños nódulos bilaterales no muestran variaciones en número ni tamaño. No se observa derrame pleural. Grandes vasos mediastínicos de calibre normal. Calcificaciones aórticas. Corazón de tamaño normal. Calcificaciones coronarias. Linfonodos mediastínicos de tamaño normal. Pequeña hernia diafragmática posterior izquierda con contenido adiposo. Esqueleto torácico sin lesiones destructivas.
Impresión diagnóstica: Desaparición de un nódulo del lóbulo superior derecho y aparición de dos pequeños nódulos en los lóbulos superiores. Resto del examen sin cambios significativos.